ANTECEDENTES: Obs. Carcinoma de células renales. No se cuenta con tomografías previas.
HALLAZGOS: Vía aérea principal permeable. No se observan imágenes de condensación pulmonar ni nódulos mayores de 5 mm de diámetro. Atelectasia lineal de la língula. Superficies pleurales sin alteraciones. Pericardio fino. Calcificación del anillo mitral. Corazón con aumento de tamaño de la aurícula izquierda. Grandes vasos mediastínicos de trayecto normal. La carótida común izquierda presenta una importante estenosis mayor del 90% en su segmento proximal. El tronco de la arteria pulmonar es de 25 mm de diámetro. Ateromatosis difusa aorto-coronaria y de vasos supraaórticas, con placas de superficie ulcerada en la aorta descendente. No se observan linfonodos mediastínicos aumentados de tamaño. Espondilosis dorsal. No se observan lesiones óseas traumáticas ni destructivas en el esqueleto torácico. Tiroides aumentada de tamaño, con nódulos hipodensos.
IMPRESIÓN: No se observa diseminación de primario conocido en tórax. Ateromatosis difusa aorto-coronaria y de vasos supra-aórticos, con estenosis crítica proximal de carótida común izquierda y placas ulceradas en aorta descendente. Bocio nodular.